Informe de TC de tórax
Descripción de hallazgos: Árbol tráqueo-bronquial principal permeable. Grandes vasos mediastínicos de trayecto y calibre normal. No hay defectos de llene en arterias pulmonares. Pulmones bien insuflados, Atelectasias bibasales mayor a derecha. No se observa derrame pleural. No se observa linfonodos mediastínicos aumentados de tamaño. Corazón de tamaño normal. Neumoperitoneo, probablemente postquirurgico.
Impresión diagnóstica: Atelectasias bibasales. Neumoperitoneo. Examen negativo para TEP.